TC de tórax
Hallazgos: Árbol traqueo-bronquial principal permeable. Enfisema centrolobulillar y paraseptal de predominio en lóbulos superiores. Leve engrosamiento de las paredes bronquiales. No se identifican imágenes de condensación ni nódulos sospechosos. Superficies pleurales y pericardio sin alteraciones. Corazón de tamaño normal. Grandes vasos mediastínicos de trayecto y calibre normales. Ateromatosis cálcica de la aortica. No se observan linfonodos mediastínicos aumentados de tamaño. Esqueleto torácico sin lesiones traumáticas ni infiltrativas evidentes. Cambios degenerativos en la columna dorsal.
Impresión: Enfisema pulmonar.